Tomografía computada de tórax
Hallazgos: Arbol traqueobronquial principal permeable. Opacidad lineal, con retracción de estructuras broncovasculares adyacentes que compromete el segmento apical del lóbulo superior derecho compatible con secuela de neumonitis actínica. Nódulo pulmonar no calcificado del segmento basal lateral del lóbulo inferior izquierdo, de 5,5 mm de diámetro, adosado a la pleura. No observo signos de compromiso pulmonar intersticial. En el mediastino no se encontró adenopatías, la aorta y la arteria pulmonar son de calibre normal. Nódulo de 5 mm densamente calcificado en segmento basal posterior del lóbulo inferior izquierdo. No observo derrame pleural ni pericárdico. Aorta torácica de calibre normal. La arteria pulmonar tiene un diámetro de 3 cm. No observo defectos de llene de las ramas intrapulmonares.
Impresión: Secuela retráctil del lóbulo superior derecho compatible con secuela actínica del parénquima pulmonar. Nódulo del lóbulo inferior izquierdo, adosado a la pleura, eventualmente controlar con tomografía computada no contrastada en 6 o 12 meses. Leve dilatación del tronco de la arteria pulmonar sugerente de hipertensión pulmonar.